TC de tórax
Hallazgos: Árbol traqueo-bronquial principal permeable. La atelectasia del lóbulo medio pasiva, probablemente segundaria a compresión del engrosamiento pleural, levemente de menor cuantía que examen previo. Engrosamiento pleural difuso y irregular, que envuelve todo el pulmón derecho y sus cisuras, que en comparación a examen previo ha disminuido levemente en volumen. No se observan otras lesiones pulmonares o nódulos pulmonares sospechosos. Múltiples adenopatías mediastínicas paratraqueales derechas bajas y altas, sub-carinales y para-esofágicas, la mayor de ellas 13 mm en su diámetro menor. Varias de estas adenopatías presentan calcificaciones y han disminuido de tamaño al comparar con estudio previo, p.ej. La adenopatía subcarinal que medía 29 mm mide 23 mm en este control. Corazón de tamaño normal. Pericardio sin alteraciones. Grandes vasos mediastínicos de trayecto y calibre normales. Arteria pulmonar de 23 mm de diámetro. Pequeña lesión esclerótica vertebral con respecto foco de artrosis, sin cambios. Prótesis mamaria derecha en la zona pectoral derecha.
Impresión: Engrosamiento pleural difuso derecho neoplásico, que en comparación a estudio previo ha disminuido de volumen y grosor. Adenopatías mediastínicas de menor tamaño respeto a estudio previo.